TOMOGRAFÍA COMPUTADA DE TÓRAX
DESCRIPCIÓN DE HALLAZGOS: Tráquea y bronquios permeables y de calibre normal. Pequeño nódulo de 3 mm en el segmento posterior del lóbulo superior derecho, no calcificado. No se observan otros nódulos ni focos de consolidación. Superficies pleurales normales. Grandes vasos de configuración normal. Aorta ascendente mide 27 mm, la aorta descendente 23. El tronco de la arteria pulmonar mide 24 mm. Linfonodos mediastínicos de tamaño normal. Placas calcificadas en el cayado aórtico.
IMPRESIÓN: Pequeño nódulo pulmonar en el lóbulo superior derecho de naturaleza indeterminada. Ateromatosis aórtica.